Tomografía computada de tórax

Descripción de hallazgos:
Vía aérea permeable. Bronquiectasias cilíndricas en el lóbulo medio, el que se encuentra marcadamente disminuido de volumen. No se observa condensaciones ni nódulos sospechosos en el parénquima pulmonar. No se observa derrame ni engrosamientos pleurales. Corazón de tamaño normal. Grandes vasos mediastínicos de calibre normal. No se identifican linfonodos mediastínicos mayores de 10 mm. Espondilosis dorsal. No se observa lesiones óseas destructivas.

Impresión:
Bronquiectasias y atelectasia del lóbulo medio, hallazgos que pueden estar en contexto de síndrome del lóbulo medio.